INFORME DE TC DE TÓRAX

HALLAZGOS:
Vía aérea principal permeable, con discreto engrosamiento de las paredes bronquiales. No se observa focos de condensación. Nódulo de 7 mm en el segmento basal lateral del lóbulo inferior derecho (imagen 192). No se observa derrame pleural. Superficie pleural lisa. Grandes vasos mediastínicos de calibre conservado. Corazón de tamaño normal. No se observa derrame pericárdico. En el mediastino anterior no se observa nódulos ni imágenes que sugieran timoma. Linfonodos mediastínicos de tamaño normal. Esqueleto torácico sin lesiones destructivas. Lesión focal hepática hipodensa de 17 mm en el segmento IV, de aspecto quístico. Algunos divertículos en la porción visible del colon, sin signos de complicación.

IMPRESIÓN:
Pequeño nódulo pulmonar derecho de naturaleza indeterminada.